HALLAZGOS:
Árbol traqueo-bronquial principal permeable. Pulmones adecuadamente insuflados, sin imágenes de condensación Nódulo en vidrio esmerilado de 5mm, con una pequeña calcificación, en la periferia del segmento anterior del lóbulo superior derecho (imagen 49) y discretas opacidades mal definidas en vidrio esmerilado, en el segmento posterior del LSD. Superficies pleurales y pericardio sin alteraciones. Corazón de tamaño normal. Grandes vasos mediastínicos de trayecto y calibre normales. El tronco de la arteria pulmonar mide 21mm de diámetro. No se observan linfonodos mediastínicos aumentados de tamaño. Esqueleto torácico sin lesiones de aspecto agresivo.

IMPRESIÓN:
Pequeño nódulo pulmonar derecho de naturaleza indeterminada. Se sugiere controlar.